TOMOGRAFÍA COMPUTADA DE TÓRAX

HALLAZGOS:
Adecuada opacificación de la arteria pulmonar y de sus ramas principales, no identificando defectos de llene sugerentes de tromboembolismo pulmonar. Tronco de la arteria pulmonar de calibre normal, mide 25 mm. Corazón de tamaño normal, con adecuada relación de las cámaras ventriculares y sin signos de sobrecarga derecha. Pericardio fino, sin derrame. Superficies pleurales sin alteraciones significativas. Pequeño defecto diafragmático basal posterior derecho (hernia de Bochdalek), con contenido adiposo y no complicada. Aorta torácica de calibre conservado, con leve ateromatosis mixta del arco y aorta descendente. Árbol traqueobronquial principal permeable. No se observan focos de condensación ni nódulos sospechosos. Quiste aéreo aislado en lóbulo superior derecho de 6 mm. Bandas atelectásicas en el aspecto posterior de ambos lóbulos inferiores. Linfonodos mediastínicos de tamaño normal. Esqueleto torácico sin lesiones agresivas.

IMPRESIÓN DIAGNÓSTICA:
Estudios sin evidencia de tromboembolismo pulmonar. Leve ateromatosis aórtica.